TC DE TÓRAX
HALLAZGOS: Se observa aorta con reemplazo valvular, la prótesis normosituada, y que despliega un funcionamiento normal al estudio dinámico con ángulo de apertura de 8º y de cierre de 130º aproximadamente. La aorta ascendente es de calibre normal, con diámetro de 2,2 cm plano valvular, 3,5 cm a nivel de los senos de Valsalva y 3,9 cm en la aorta ascendente porción tubular. No hay evidencia de disección, hematoma mural ni otras alteraciones. Arco aórtico de calibre normal, origen normal de los troncos supraaórticos. Aorta descendente de calibre y trayecto normal. Las arterias coronarias se observan permeables en sus trayectos proximales. Válvula protésica mitral normosituada, con funcionamiento normal al estudio dinámico. No hay derrame pericárdico. Árbol traqueo bronquial principal permeable. En el parénquima pulmonar no se observan focos de condensación. Banda atelectásica de lóbulo inferior izquierdo. No hay derrame pleural.
IMPRESIÓN: Control de prótesis bi valvular, normosituadas y con funcionamiento normal. No hay alteraciones de aorta torácica.